Descripción de hallazgos:
Aorta de morfología y calibre normal. No se observan hematomas periaórticos ni imágenes de disección. Corazón de tamaño normal. No se observa derrame pericárdico. Territorio vascular pulmonar normal. Pequeño nódulo pulmonar subpleural de 5 mm en el lóbulo inferior derecho. Adyacente a éste hay otros dos pequeños nódulos tenues de 2 y 3 mm. No se observan focos de condensación ni áreas de aumento de densidad en vidrio esmerilado. Superficies pleurales normales. Fractura en el tercio medio del esternón de rasgo oblicuo. No se observa hematoma adyacente. Arterias mamarias de calibre normal y permeables.

Impresión diagnóstica:
Fractura esternal. Pequeños nódulos pulmonares derechos de aspecto tomográfico indeterminado.